Hallazgos:
Arbol traqueobronquial principal permeable. Se observa atelectasia y condensación en segmentos basales del lóbulo inferior izquierdo asociado a ascenso de diafragma izquierdo. Se observa un nódulo pulmonar en vidrio esmerilado en el segmento apico-posterior del lóbulo superior izquierdo de 6.0 mm. Leve derrame pleural izquierdo, disminuido con respecto a examen previo Derrame pericárdico laminar infero-lateral derecho, ha disminuido comparativo a examen anterior. Corazón de tamaño normal. Superficie pleural y pericárdica sin alteraciones. Grandes vasos mediastínicos de trayecto y calibre normal. No se observan linfonodos mediastínicos aumentados de tamaño. Esqueleto torácico sin lesiones líticas expansivas. Engrosamiento de suprarrenal izquierda, difuso.

Impresión:
En remisión del derrame pleural y pericárdico Atelectasia y condensación basal izquierda Nódulo en vidrio esmerilado en lóbulo superior izquierdo, se sugiere controlar